DESCRIPCIÓN DE HALLAZGOS: Examen técnicamente adecuado, con buena opacificación de la arteria pulmonar y sus ramas. No se observan defectos de llene en el árbol arterial pulmonar compatibles con trombos. Tronco de la arteria pulmonar de 25 mm de diámetro. Relación VD/VI < 1. Ambos valores en rango normal. Grandes vasos mediastínicos sin alteraciones. Corazón de tamaño normal. No se observa derrame pericárdico. Adenopatías paraaórtica y paratraqueal inferior de 12 mm. Linfonodos hiliares izquierdos aumentados de tamaño. Pequeña hernia hiatal por deslizamiento. Engrosamiento pleural izquierdo de morfología irregular con densidad que varía entre 10 y 45 UH. Es dudoso la presencia de derrame asociado. Pulmones sin imágenes de condensación. Nódulo pulmonar de 6 mm en el segmento superior del LID. Atelectasias subsegmentarias en el LII. Espondilosis de la columna dorsal.
IMPRESIÓN: Examen sin evidencias de tromboembolismo pulmonar. Engrosamiento pleural izquierdo irregular que puede corresponder a una enfermedad neoplásica. Adenopatías hiliares izquierdas. Se sugiere considerar evaluación histológica o eventualmente un PET-CT. Pequeño nódulo pulmonar derecho de naturaleza indeterminada.